Tomografía computada de tórax
Hallazgos: Examen técnicamente adecuado, con buena opacificación de la arteria pulmonar y sus ramas. No se observan defectos de llene en el árbol arterial pulmonar compatibles con trombos. Tronco de la arteria pulmonar de 29 mm de diámetro. Cámaras cardiacas de tamaño conservado, con relación VD/VI < 1. Pericardio sin alteraciones. Escasa cantidad de placas ateromatosas calcificadas en el arco aórtico. Grandes vasos mediastínicos sin alteraciones. No se observan linfonodos mediastínicos ni hiliares aumentados de tamaño. Leve derrame pleural bilateral. Árbol traqueo-bronquial principal permeable. Pulmones adecuadamente insuflados, sin imágenes de condensación ni nódulos. Atelectasias pasivas subsegmentarias bibasales. Esqueleto torácico sin lesiones. Catéter venoso derecho con extremo distal en vena cava superior.
Impresión: Examen sin evidencias de tromboembolismo pulmonar. Leve derrame pleural bilateral asociado a atelectasias pasivas subsegmentarias bibasales. Leve enfermedad ateromatosa aórtica.